INFORME DE TC DE TÓRAX
HALLAZGOS: Examen técnicamente adecuado, con buena opacificación de la arteria pulmonar y sus ramas. No se observan defectos de llene en el árbol arterial pulmonar compatibles con trombos. Tronco de la arteria pulmonar de 21 mm de diámetro. Cámaras cardiacas de tamaño conservado, con relación VD/VI < 1. Grandes vasos mediastínicos de calibre normal. Ateromatosis aórtica y coronaria. No se observan linfonodos mediastínicos aumentados de tamaño. Superficies pleurales y pericardio sin alteraciones. Árbol traqueo-bronquial principal permeable. Pulmones adecuadamente insuflados, Nódulo sólido de 7 mm en segmento antero-medial del lóbulo inferior izquierdo (imagen 249). Múltiples lesiones escleróticas que comprometen la columna vertebral.
IMPRESIÓN: Examen sin evidencias de tromboembolismo pulmonar. Nódulo pulmonar sólido izquierdo de naturaleza indeterminada. Múltiples lesiones óseas escleróticas compatibles con implantes secundarios.